TC de tórax

Descripción de hallazgos:
La masa del lóbulo inferior izquierdo ha disminuido su diámetro transverso de 2.3 x 1.6 cm Ha disminuido de tamaño el conglomerado de adenopatías en el hilio izquierdo. Medía aproximadamente 2 cm. en el eje transverso y actualmente mide 1.3 cm. Con esto ha disminuido la compresión u ocupación del lumen de la arteria pulmonar interlobar izquierda, si bien se observa de calibre disminuido. No es posible descartar la existencia de un trombo periférico en esta arteria. Las adenopatías inferiores del hilio derecho han disminuido de 2.5 cm. a 1.9 cm. de diámetro. Las adenopatías superiores del hilio derecho han disminuido de 1.7 a 0.8 cm. Los nódulos pulmonares menores de 1 cm de diámetro visibles en examen previo, han disminuido de tamaño en su mayoria, algunos han desparecido y otros permanecen estables. No se han agregado nuevos nódulos pulmonares. Persisten las imágenes de aumento de grosor del intersticio axial y periferico sugerentes de compromiso del conectivo linfático. Lesiones líticas y escleróticas en columna vertebral, en esternón y costillas sin variaciones. Cámaras cardíacas de tamaño normal. No se observa derrame pleural. No se observa derrame pericárdico.

Impresión:
Control de Ca pulmonar etapa IV con disminución de tamaño de la masa del lóbulo inferior, disminución de tamaño de los ganglios hiliares. Las lesiones pulmonares subcentrimétricas permanecen estables, otras han disminuido de tamaño y otras han desaparecido. Persitencia de las imagénes sugerentes de linfangitis carcinomatosa.